HALLAZGOS:
Árbol traqueobronquial principal permeable. No se observa focos de condensación. Pequeños nódulos de 3 mm en lóbulo superior derecho y lóbulo medio (imagen 132 y 155 respectivamente), estables. No han aparecido nuevos nódulos. Persisten las tenues densidades micronodulares en vidrio esmerilado periféricas en los lóbulos superiores, con aspecto de bronquiolitis respiratoria en relación con hábito tabáquico. Trazas de enfisema centrolobulillar y paraseptal leve, estable. No se observa derrame pleural ni pericárdico. Grandes vasos del mediastino permeables y de calibre normal. Pequeñas placas de ateroma cálcicas en el arco aórtico. Corazón de tamaño normal. Calcificaciones en arterias coronarias. Linfonodos mediastínicos e hiliares de tamaño normal. Esqueleto torácico sin lesiones infiltrativas.

IMPRESIÓN:
Examen sin hallazgos sugerentes de diseminación torácica.